TC DE TÓRAX
DESCRIPCIÓN DE HALLAZGOS: Tráquea y bronquios permeables, de calibre conservado. Engrosamiento bronquial bilateral. Enfisema pulmonar centrolobulillar de predominio en los lóbulos superiores. Escasos imágenes nodulares superiores, asociado algunas imágenes quísticas de pared relativamente gruesa, bien delimitados. Granuloma calcificado en el lóbulo superior derecho. En la regiones inferiores no se observan nódulos. No se debe observan focos de condensación. Superficies pleurales normales, sin derrame. Grandes vasos del mediastino de trayecto y calibre normal. Corazón de tamaño normal. No se observan linfonodos hiliares o mediastínicos aumentados de tamaño. No se identifican lesiones óseas.
IMPRESIÓN: Granuloma calcificado residual en el vértice derecho. Leve enfisema pulmonar. Pequeños nódulos y lesiones quísticas superiores, que impresiona en el contexto de una Histiocitosis.